TOMOGRAFÍA COMPUTADA DE TÓRAX
HALLAZGOS: Vía aérea principal permeable. Pulmones sin imágenes de condensación ni nódulos mayores de 5 mm. Corazón de tamaño normal. Grandes vasos mediastínicos de calibre y trayecto conservado. Pericardio y pleuras sin alteraciones. No se observa linfonodos mediastínicos aumentados de tamaño. Esqueleto torácico sin lesiones traumáticas ni infiltrativas.
IMPRESIÓN: Examen sin hallazgos patológicos.